Informe de TC de tórax
Hallazgos: Árbol traqueobronquial principal permeable. Tenues densidades centrolobulillares bilaterales distribuidas predominantemente en lóbulos superiores. No se observan focos de condensación ni nódulos sospechosos. Superficies pleurales y pericardio sin alteraciones. Corazón de tamaño normal. Grandes vasos mediastínicos de trayecto y calibre conservados. Pequeña placa calcificada en arco aórtico. No se observan linfonodos mayores a 10 mm. Esqueleto torácico sin lesiones de aspecto agresivo.
Impresión: Densidades centrolobulillares compatibles con bronquiolitis respiratoria asociada a hábito tabáquico. Leve ateromatosis aortica.